TC de tórax
Descripción de hallazgos: Árbol traqueo-bronquial principal permeable. Bandas atelectásicas en lóbulo superior derecho, lóbulo medio y língula. Leve engrosamiento difuso de las paredes bronquiales. Pulmones sin imágenes de condensación ni nódulos sospechosos. Superficies pleurales y pericardio sin alteraciones. Corazón de tamaño normal. Grandes vasos mediastínicos de trayecto y calibre normales. No se observan linfonodos mediastínicos aumentados de tamaño. Esqueleto torácico sin lesiones traumáticas ni infiltrativas evidentes.
Impresión diagnóstica: Cambios de aspecto inflamatorio en vía aérea. Atelectasias subsegmentarias de lóbulo medio y língula.